Tomografía computada de tórax

Descripción de hallazgos:
Tráquea y bronquios principales permeables. Enfisema, áreas nodulares peribronquiales con algunos nódulos cavitados, y dilatación de los bronquios correspondientes en los lóbulos superiores, sin cambios. Cambios posquirúrgicos en el lóbulo superior derecho, persistiendo leve engrosamiento nodular de la cisura menor. Persisten los nódulos pulmonares bilaterales, más abundantes en las bases, sin cambios. En el segmento basal anterior del lóbulo inferior derecho, inmediatamente adyacente al diafragma, hay un area de consolidación nodular de 15mm de bordes tenuemente espiculados, No se observa derrame pleural. Aorta torácica con ateromatosis más acentuada en el arco, arteria pulmonar de calibre normal. Catéter venoso subclavio izquierdo con extremo distal en vena cava superior. Corazón de tamaño normal. Linfonodos mediastínicos paratraqueales inferiores y subcarinales, si bien no mayores de 10 mm.

Impresión:
Opacidad nodular en LID, puede corresponder a foco inflamatorio, pero se sugiere controlar para descartar origen neoplasico. Nódulos pulmonares de aspecto indeterminado, sin cambios. Cambios postquirúrgicos en lóbulo superior derecho. Enfisema y lesiones de aspecto cicatricial sin cambios. Ateromatosis de la aorta torácica.